Descripción de hallazgos: Vía aérea central permeable. Pulmones regularmente insuflados, con escasas opacidades reticulares subpleurales en los lóbulos inferiores que se revierten en posición prono. Banda atelectásica basal izquierda. Aorta y arteria pulmonar de calibre normal. Corazón de tamaño conservado. No observo alteraciones pericárdicas. El esófago torácico es de características normales a este método de estudio. Nódulo subpleural de 3 mm. en segmento superior del lóbulo inferior izquierdo. No observo adenopatías mediastínicas.
Impresión: Diminuto nódulo pulmonar sugerente de un linfonodo.